Tomografía computada de tórax

Hallazgos:
Tráquea y bronquios permeables, de calibre conservado. Parénquima pulmonar de estructura normal, sin focos de condensación. No se observan nódulos sospechoso. No se observa derrame pleural. Grandes vasos de trayecto y calibre conservado. Prótesis valvular aórtica. Ateroesclerosis aórtica. Corazón de tamaño normal. Pericardio sin alteraciones. Linfonodos hiliares y mediastínicos normales. Suturas metálicas esternales.

Impresión:
Examen sin hallazgos sugerente de diseminación en el tórax.